Informe de TC de tórax

Hallazgos:
Catéter de quimioterapia subclavio izquierdo con su extremo distal en vena cava superior. Árbol tráqueo-bronquial principal permeable. Grandes vasos mediastínicos de trayecto y calibre normal. Pulmones bien insuflados, sin sombras de condensación. Pequeños nodulos pulmonares de 4 mm y 3 mm. perifisural en el segmento anterior del lóbulo inferior derecho y en el segmento basal posterior del lóbulo inferior izquierdo respectivamente, ya presentes en estudio de año 2008 y sin variación. No se observa derrame pleural. No se observa linfonodos mediastínicos aumentados de tamaño. Corazón de tamaño normal.

Impresión:
Control de tumor testicular. Nódulos pulmonares estables, de aspecto benigno.